Informe de TC de tórax
Descripción de hallazgos: Examen técnicamente adecuado, con buena opacificación de la arteria pulmonar y sus ramas. No se observan defectos de llene endovasculares en el árbol arterial pulmonar. Tronco de la arteria pulmonar de 31mm de diámetro. Relación VD/VI < 1. Grandes vasos mediastínicos permeables. Ateromatosis cálcica aórtica. Arterias bronquiales de calibre normal. Linfonodos mediastínicos levemente aumentados de tamaño. Corazón de tamaño normal. Calcificaciones a nivel del plano valvular aórtico. Pericardio sin alteraciones. Leve-moderado derrame pleural bilateral. Árbol traqueo-bronquial principal permeable. Extensos focos de condensación pulmonar bilaterales, de predominio en los segmentos posteriores de los lóbulos superiores y en los segmentos superiores de los lóbulos inferiores, asociadas a áreas de densidad en vidrio esmerilado más difusas, engrosamiento de paredes bronquiales y de septos interlobulillares. No se observan nódulos o masas pulmonares. Esqueleto torácico sin lesiones.
Impresión diagnóstica: Examen sin evidencias de tromboembolismo pulmonar. Focos de condensación pulmonar bilaterales con áreas de densidad en vidrio esmerilado y engrosamiento de paredes bronquiales y septos interlobulillares, asociado a leve-moderado derrame pleural, hallazgos que son compatibles con edema pulmonar. No es posible descartar que algunos de los focos de condensación correspondan a sangramiento pulmonar.